Informe de TC de tórax
Descripción de hallazgos: Tráquea y bronquios permeables, de calibre normal. En el parénquima pulmonar se observan múltiples opacidades nodulares centrolobulillares de predominio central y aumento de densidad en vidrio esmerilado en las regiones posteriores basales, sugerentes de sangramiento pulmonar. Grandes vasos de trayecto y calibre conservado. El tronco de la arteria pulmonar principal mide 29 mm. Aorta de calibre conservado. No se observa dilatación de arterias bronquiales. Pequeño defecto de llene en arteria para el segmento lingular inferior, de aspecto lineal, que impresiona corresponder a un trombo crónico. Corazón de tamaño normal. Linfonodos hiliares y mediastínicos sin alteraciones. No se observan evidentes malformaciones vasculares pulmonares. Hernia hiatal por deslizamiento con gran parte del estómago en el tórax.
Impresión: Opacidades pulmonares sugerentes de hemorragia pulmonar. Pequeño trombo de aspecto crónico en la arteria segmentaria lingular inferior. Hernia hiatal por deslizamiento.